Antecedentes:
Neoplasia pulmonar. Se compara con tomografía de julio de 2018.

Hallazgos:
La masa pulmonar apical derecha ha disminuido de tamaño, medía 4,2 x 3,12 cm y mide 3,6 x 1,8 cm los mismos diámetros. No se han agregado otras lesiones nodulares. Opacidades centrolobulillares con densidad en vidrio esmerilado en el segmento posterior del lóbulo superior a derecha y focos de vidrio esmerilado en el segmento anterior del lóbulo superior izquierdo. Enfisema pulmonar y leves cambios fibrosos sin variaciones. Corazón y grandes vasos sin variaciones. Ha disminuido imagen de infiltración neoplásica en el hilio derecho. También ha disminuido de tamaño la adenopatía paratraqueal derecha, medía 18 mm y mide 15 mm en este control. Estructura ósea sin lesiones destructivas o infiltrativas.

Impresión:
Disminución de tamaño de la masa pulmonar superior derecha. Disminución del compromiso neoplásico hiliar derecho. Disminución de tamaño de adenopatía paratraqueal derecha. Aparición de focos de vidrio esmerilado en ambos lóbulos superiores, posiblemente inflamatorios. Resto del estudio sin cambios.